TC DE TÓRAX

DESCRIPCIÓN DE HALLAZGOS:
Árbol traqueo-bronquial principal permeable. No se identifica focos de condensación ni nódulos de carácter sospechoso. Bandas atelectásicas en los segmentos basales de los lóbulos inferiores. Superficies pleurales y pericardio sin alteraciones. Corazón de tamaño normal. Grandes vasos mediastínicos de calibre y trayecto normales. No se observa linfonodos mediastínicos aumentados de tamaño. Nódulos hipodensos en el lóbulo tiroideo izquierdo. Esqueleto torácico sin lesiones traumáticas ni infiltrativas evidentes.

IMPRESIÓN DIAGNÓSTICA:
Examen sin evidencias de diseminación torácica de primario conocido. Nódulos tiroideos.